TC de tórax
Descripción de hallazgos: Árbol tráqueo-bronquial principal permeable. No se observan imágenes de condensación. Pequeñas opacidades nodulares peribronquiales y escaso vidrio esmerilado asociadas a algunas imágenes de impactación mucosa en segmentos basales posterior, lateral y anterior del lóbulo inferior derecho. Opacidad nodular de 5 mm, poligonal en el segmento anteromedial del lóbulo inferior izquierdo, que puede corresponder a un linfonodo intrapulmonar. Superficies pleurales y pericardio sin alteraciones. Grandes vasos mediastínicos de calibre y trayecto conservado. Corazón de tamaño normal. No se observa linfonodos mediastínicos ni axilares aumentados de tamaño. No se identifican lesiones óseas traumáticas ni destructivas evidentes en esqueleto torácico.
Impresión: Pequeñas opacidades nodulares peribronquiolares en segmentos basales de lóbulo inferior derecho, posiblemente contexto de bronquiolitis infecciosa.